Informe de TC de tórax

Hallazgos:
Tráquea y bronquios principales de calibre normal, permeables. Pequeño nódulo sólido de 3 mm en segmento lateral del lóbulo inferior izquierdo (imagen 196). No se observan otros nódulos pulmonares mayores de 3 mm. No se identifican focos de condensación. Superficies pleurales sin alteraciones. Mínima cantidad de líquido pericárdico. Corazón de tamaño normal. Grandes vasos mediastínicos de calibre y trayecto conservados. No se identifican adenopatías en mediastino. Esqueleto torácico sin lesiones infiltrativas evidentes. Nódulo suprarrenal izquierdo, con densidad menor a 10 UH, sugerente de adenoma.

Impresión:
Pequeño nódulo en el lóbulo inferior izquierdo, indeterminado.